HALLAZGOS:
Examen técnicamente adecuado, con buena opacificación de la arteria pulmonar y sus ramas. No se identifican defectos de llene en el árbol arterial bronquial sugerentes de trombos. Tronco de la arteria pulmonar de calibre normal, mide 22 mm de diámetro. Cámaras cardiacas de tamaño conservado, con relación VD/VI < 1. Grandes vasos mediastínicos permeables y de calibre conservado. Algunas placas ateromatosas hipodensas parcialmente calcificadas en aorta torácica. Algunos linfonodos en mediastino y en ambos hilios pulmonares menores de 10 mm. Pericardio sin alteraciones. Árbol traqueo-bronquial principal permeable. Pulmones sin imágenes de condensación ni nódulos sospechosos. Atelectasia parcial del segmento superior y bandas atelectásicas en los segmentos basal medial y basal posterior del lóbulo inferior derecho. Discreta opacidad en vidrio esmerilado adyacente. Los bronquios segmentarios para el lóbulo inferior derecho se observan permeables. Tenues opacidades en vidrio esmerilado subpleurales en ambas bases, algo mayores a derecha. Derrame pleural laminar derecho. No se observa derrame pleural a izquierda. No se identifican lesiones óseas destructivas evidentes en esqueleto torácico. Leves cambios degenerativos de la columna dorsal.

IMPRESIÓN DIAGNÓSTICA:
Examen sin evidencias de tromboembolismo pulmonar. Bandas atelectásicas en lóbulo inferior derecho y tenues opacidades en vidrio esmerilado, que pueden ser de origen residual dado antecedentes de neumonía en resolución. Derrame pleural laminar derecho. Leve ateromatosis aórtica.